Informe de TC de tórax
Descripción de hallazgos: Examen técnicamente adecuado, con buena opacificación de la arteria pulmonar y sus ramas. No se observan defectos de llene en el árbol arterial pulmonar compatibles con trombos. Tronco de la arteria pulmonar de 30 mm de diámetro. Cámaras cardiacas de tamaño conservado, con relación VD/VI < 1. Grandes vasos mediastínicos sin alteraciones. No se observan linfonodos mediastínicos aumentados de tamaño. Superficies pleurales y pericardio sin alteraciones. Árbol traqueo-bronquial principal permeable. No se observan imágenes de condensación ni nódulos sospechosos. Esqueleto torácico sin lesiones traumáticas ni infiltrativas evidentes. Cuerpo denso de 6 mm posiblemente calcificado adyacente a la pared externa de la cuervatura mayor del estómago. Imágenes de baja densidad que podrían corresponder a nódulos tiroideos.
Impresión diagnóstica: Examen sin evidencias de tromboembolismo pulmonar. Aumento de diámetro del tronco de la arteria pulmonar. Posibles nódulos tiroideos